INFORME DE TC DE TÓRAX

HALLAZGOS:
Se obtiene contraste adecuado de la arteria pulmonar y sus ramas. No se observa defectos de llene sugerente de trombos. El tronco de la arteria pulmonar se observa de calibre normal. Las cámaras cardíacas se observan de tamaño normal. Relación ventrículo derecho-ventrículo izquierdo menor a 1. No se observa derrame pericárdico. Árbol tráqueo bronquial principal permeable. No se observa foco de condensación.